TC DE TÓRAX
HALLAZGOS: Se aprecia dilatación aneurismática fusiforme de aorta torácica que se extiende desde la porción sinusal hasta el arco aórtico, proximal al origen del tronco braquiocefálico, con un diámetro máximo de 50 mm, sin cambios significativos respecto estudio previo. También se observa clips perivasculares en relación a cambios por cirugía de reparación de coartación aórtica, la que tampoco muestra cambios. Válvula aórtica bicúspide de velos finos, no calcificados, sin cambios. La aorta torácica presenta los siguientes calibres: Segmento Medida (mm) Anillo valvular aórtico 23 x 17 Porción sinusal 34 x 31 Unión sino-tubular 35 x 31 Aorta ascendente proximal 50 x 47 Aorta ascendente distal 28 x 27 Arco aórtico transverso 20 x 19 Arco aórtico distal 17 x 17 Istmo 17 x 16 Aorta descendente 16 x 16 Aorta infradiafragmática 16 x 14 Aorta a la altura del tronco celíaco 15 x 14 Aorta a la altura de la arteria mesentérica superior 13 x 13 Aorta a la altura de las arterias renales 12 x 12 Tronco de la arteria pulmonar de 18 mm de diámetro. No se observa colaterales. Orígenes de los troncos supraaórticos, tronco celíaco, arteria mesentérica superior y arterias renales permeables y de calibre normal. Corazón de tamaño normal. Adecuado grosor de la pared ventricular izquierda. No se observa linfonodos mediastínicos aumentado de tamaño. No se observa derrame pleural ni pericárdico. Tráquea y bronquios principales permeables. No se identifica imágenes de condensación ni nódulos pulmonares sospechosos. Banda atelectásica lingular. Esqueleto torácico sin lesiones traumáticas ni de aspecto agresivo. Imágenes hipodensas renales y hepáticas, de aspecto quístico. Calcificaciones en ambos senos renales de hasta 4 mm, sin dilatación de la pelvis renal.
IMPRESIÓN DIAGNÓSTICA: Dilatación de la aorta ascendente, sin cambios significativos. Válvula aórtica bicúspide. Nefrolitiasis bilateral no obstructiva.